Informe de TC de tórax
Hallazgos: Aorta torácica permeable, de calibre y trayecto conservados en todos sus segmentos. Escasa ateromatosis cálcica aórtica. Troncos supraaórticos permeables y de calibre normal. Origen común de la arteria carótida izquierda y tronco braquicefálico. Calcificaciones parietales del tronco braquiocefálico y subclavia derecha. Tronco de la arteria pulmonar de calibre normal, mide 27 mm de diámetro. No se observa defectos de llene en el árbol arterial pulmonar compatibles con trombos. No se observa signos de sangrado activo en el tórax. Corazón de tamaño normal, no se observa derrame pericárdico. Calcificaciones coronarias. Adenopatía paratraqueal superior derecha de 12 mm, de menor tamaño en comparación a estudio previo. Resto de los linfonodos de tamaño normal. No se observa derrame pleural. Calcificación pleural pequeña en el segmento superior del lóbulo inferior izquierdo. Árbol traqueo-bronquial principal permeable. Pulmones sin imágenes de condensación ni nódulos sospechosos. Atelectasias subsegmentarias de lóbulos inferiores y lingular. Esqueleto torácico sin lesiones infiltrativas. Osteopenia difusa. Secuelas de fracturas costales bilaterales. Cambios degenerativos de la columna dorsal. Dilatación esofágica, con engrosamiento parietal concéntrico no estenosante del tercio proximal, que pudiera ser inflamatorio. Colección líquida paraesofágica izquierda de 23 x 35 mm,
Impresión: Sonda enteral transesofágica avanzada al fondo gástrico. Catéter venoso yugular derecho con extremo distal en vena cava superior.